Tomografía computada de tórax

Descripción de hallazgos:
Examen técnicamente adecuado, con adecuada opacificación de la arteria pulmonar y sus ramas. No se observan defectos de llene en el árbol arterial pulmonar compatibles con trombos. Tronco de la arteria pulmonar de 26 mm de diámetro. Cámaras cardiacas de tamaño conservado, con relación VD/VI < 1. Pericardio sin alteraciones. Restantes grandes vasos mediastínicos sin alteraciones. No se observan linfonodos mediastínicos aumentados de tamaño. Leve derrame pleural izquierdo. Árbol traqueo-bronquial principal permeable. No se observa imágenes de condensación. Atelectasias subsegmentarias bibasales. Nódulo en vidrio esmerilado de 5 mm en segmento anterior del LID (imagen 210 SE2). Esqueleto torácico sin lesiones traumáticas ni infiltrativas evidentes. Bazo aumentado de tamaño, mide 156 mm de eje mayor en sus porciones visualizadas.

Impresión:
Examen sin evidencias de tromboembolismo pulmonar. Leve derrame pleural izquierdo. Nódulo en vidrio esmerilado basal derecho, de naturaleza indeterminada. Se sugiere controlar en 3 meses. Esplenomegalia.